Informe de TC de tórax
Hallazgos: Examen técnicamente adecuado, con buena opacificación de la arteria pulmonar y sus ramas. No se observan defectos de llene en el árbol arterial pulmonar compatibles con trombos. Tronco de la arteria pulmonar de 24 mm de diámetro. Cámaras cardiacas de tamaño conservado, con relación VD/VI < 1. Grandes vasos mediastínicos sin alteraciones. No se observan linfonodos mediastínicos aumentados de tamaño. Superficies pleurales y pericardio sin alteraciones. Árbol traqueo-bronquial principal permeable. Foco de condensación del segmento basal posterior del lóbulo inferior derecho. Engrosamiento septal liso de predominio en ambas bases, puede traducir congestión pulmonar. Derrame laminar derecho Esqueleto torácico sin lesiones.
Impresión: Examen sin evidencias de tromboembolismo pulmonar. Foco de condensación inferior derecho. Derrame pleural laminar ipsilateral. Algunos signos de congestión pulmonar y edema instersticial.